Hallazgos: Árbol traqueo bronquial principal permeable. No se observa focos de condensación. Tenues opacidades nodulares en vidrio esmerilado del lóbulo medio. Persiste tenue nódulo lingular de 6 mm (imagen 72) sin cambios significativos. Ell nódulo del segmento apical del lóbulo superior izquierdo impresiona corresponder a cruce de estructuras vasculares. No han aparecido nuevos nódulos. Atelectasias subsegmentarias basales bilaterales. No se observa engrosamiento ni derrame pleural. Corazón de tamaño normal. No se observa engrosamiento ni derrame pericárdico. Disminución del calibre del tronco venoso braquio cefálico izquierdo, asociado a la presencia de un catéter de reservorio pectoral izquierdo, cuyo extremo distal discurre por dicha vena y se ubica finalmente en vena cava superior. Resto de los vasos mediastínicos sin alteraciones. No se observa linfonodos mediastínicos ni hiliares aumentados de tamaño. Hernia diafragmática posterior izquierda con contenido adiposo, sin cambios. Tiroides heterogénea con áreas nodulares hipodensas en el lóbulo derecho, sin cambios. Esqueleto torácico sin lesiones óseas destructivas.
Impresión: Nódulo lingular sin cambios y persistencia de las opacidades en vidrio esmerilado del lóbulo medio.